TOMOGRAFÍA COMPUTADA DE TÓRAX

HALLAZGOS:
Arbol tráqueo bronquial principal permeable. Algunas irregularidades parietales en bronquios principales y segmentarios sugerentes de secreción. Pulmones parcialmente insuflados. Opacidades bilaterales en vidrio esmerilado de predominio bibasal, asociado a bronquiolectasias de tracción y micro-panalización de predominio periférico en bases y lóbulos superiores. En ambos campos de predominio superior se observan algunos pequeños focos de condensación irregular peribroncovasculares y periféricos. Escasa panalización. Pequeños nódulos pulmonares bilaterales menores a 4 mm. Grandes vasos mediastínicos de trayecto habitual. El tronco de la arteria pulmonar mide 32 mm., la aorta descendente mide 36 mm. y la aorta descendente mide 22 mm. Se observan placas ateromatosas en el arco, en la aorta descendente y en la subclavia izquierda. Corazón de tamaño normal. No hay evidencias de derrame pleural ni pericardico. Linfonodos mediastínicos levemente aumentados de tamaño. Esqueleto torácico sin lesiones óseas significativas.

IMPRESIÓN:
Signos de enfermedad pulmonar intersticial fibrosa. Los focos de relleno alveolar peribroncovasculares pueden corresponder a focos de neumonia organizada. Estos hallazgos pueden estar en el contexto de enfermedad del tejido conectivo en estudio. Pequeños nódulos pulmonares de aspecto indeterminado. Aumento de calibre de la arteria pulmonar. Ateromatosis calcificada aórtica.